TC DE TÓRAX
DESCRIPCIÓN DE HALLAZGOS: Artefacto de movimiento respiratorio, que degrada la calidad del estudio. Vía aérea principal permeable. Traqueostomía, bien situada. El foco de condensación del LSD antes descrito actualmente corresponde a un área bien delimitada, con realce periférico y contenido líquido y gas de 72 x 37 mm. Ha aumentado el compromiso pulmonar de los lóbulos inferiores, que se encuentran atelectásicos, especialmente a derecha, donde además se observa una área mal delimitada que compromete los segmentos basales lateral y anterior, que no realza tras la administración de medio de contraste, con áreas hipodensas en su interior. Persisten nódulos y focos de relleno alveolar bilaterales cavitados, en el LSI de mayor tamaño que en examen previo. Derrame pleural bilateral moderado a derecha y leve a izquierda, de mayor cuantía que en examen previo. No se observa neumotórax. Grandes vasos mediastínicos permeables. Catéter central derecho con extremo distal en vena cava superior. Corazón aumentado de tamaño, con crecimiento del VI. Linfonodos mediastínicos menores de 10 mm. No se observa colecciones mediastínicas. Esqueleto torácico sin lesiones destructivas.
IMPRESIÓN: Hallazgos compatibles con absceso pulmonar del LSD. Neumonía necrotizante en LID. Nódulos y focos de relleno alveolar cavitados bilaterales, compatibles con embolías sépticas. Derrame pleural bilateral, de mayor cuantía que en examen previo. Cardiomegalia.